Informe de TC de tórax
Descripción de hallazgos: Se logra adecuado contraste a nivel de arteria pulmonar y ramas segmentarias. No se observan defectos de llene sugerentes de trombos. Arteria pulmonar a nivel de la bifurcación de calibre normal. Cámaras cardiacas de tamaño normal, sin desviación de septo y con relación VD/VI menor a 1. Árbol tráqueo-bronquial principal permeable. Con leve desviación hacia la derecha. Grandes vasos mediastínicos de trayecto y calibre normal. Volumen pulmonar izquierdo disminuido, con presencia de focos de relleno alveolar en ambos lóbulos, asociados a vidrio esmerilado. Derrame pleural izquierdo, de leve cuantía, pero con áreas encapsuladas, presenta burbujas de aire y elementos hiperdensos de material de pleurodesis. Engrosamiento pleural difuso con espesor de hasta 8 mm. y predominio en la región basal. Adenopatía subcarinal de 13 mm. con centro necrótico, adenopatía paracardíaca izquierda de 13 mm. estos correspondían a linfonodos de menos de 5 mm en estudio previo.
Impresión diagnóstica: Examen negativo para tromboembolismo pulmonar. Acentuado engrosamiento pleural, asociado a adenopatías no evidentes en estudio previo, plantea origen neoplásico; dada la necrosis central nodal se sugiere descartar tuberculosis. Neumonia izquierda.